Informe de TC de tórax
Hallazgos: Árbol tráqueo-bronquial principal permeable. Grandes vasos mediastínicos de trayecto y calibre normal. Pulmones bien insuflados, sin imágenes de condensación. Tenues imágenes nodulares en los lóbulos superiores centrolobulillares. No se observa derrame pleural. No se observa linfonodos mediastínicos aumentados de tamaño. Corazón de tamaño normal. El engrosamiento visible en la radiografía corresponde a tejido adiposo extrapleural y los músculos intercostales, sin significado patológico.
Impresión: Aparente engrosamiento pleural apical izquierdo dado por tejido adiposo extrapleural y musculatura intercostal. Signos de bronquiolitis respiratoria asociada al tabaco.